Descripción de hallazgos:
Examen técnicamente adecuado, con buena opacificación de la arteria aorta. Porción sinusal y aorta ascendente, de calibre y trayecto conservados. Arco aórtico y troncos supraaórticos de calibre y trayecto conservados. Se identifica inicio de flap de disección aórtica distal al ostium de la arteria subclavia izquierda, extendiéndose hacia causal hasta la aorta descendente. Contenido hipodenso en el lumen falso compatibles con trombos. Estrechez en aorta descendente posterior a la emergencia de la arteria subclavia izquierda El tronco celiaco, las arterias mesentéricas superior e inferior y las arterias renales nacen desde el lumen verdadero y se aprecian permeables. . Arterias renales permeables, de calibre conservado, sin áreas de estenosis. No se observan formaciones aneurismáticas. Tronco de la arteria pulmonar de 26 mm de diámetro. Cámaras cardiacas de tamaño conservado, con relación VD/VI < 1. Grandes vasos mediastínicos sin alteraciones. Marcada dilatación y tortuosidad de las arterias bronquiales. No se observan linfonodos mediastínicos aumentados de tamaño. Superficies pleurales y pericardio sin alteraciones. Árbol traqueo-bronquial principal permeable. Pulmones adecuadamente insuflados, sin imágenes de condensación ni nódulos. Esqueleto torácico sin lesiones.

Impresión diagnóstica:
Disección aórtica Stanford B, sin extensión hacia la aorta abdominal. Marcada dilatación y tortuosidad de las arterias bronquiales. Nota: Se notifica a médico de urgencias Dra. [NOMBRE] de diagnostico de disección aortica